Tomografía computada de tórax

Hallazgos:
Examen técnicamente adecuado, con buena opacificación de la arteria pulmonar y sus ramas. No se observa defectos de lleve sugerentes de trombos. Tronco de la arteria pulmonar mide 37 mm. Aumento de tamaño del ventrículo derecho y rectificación del septum IV, con relación VD/VI > 1. Calcificación del plano valvular aórtico. Restantes grandes vasos mediastínicos de trayecto y calibre normal. Calcificaciones parietales en aorta y vasos coronarios. No se observa adenopatías mediastínicas. Leve derrame pleural bilateral, mayor a derecha. Vía aérea central permeable. Tubo endotraqueal insinuado en bronquio derecho. Extensas condensaciones y opacidades en vidrio esmerilado, peribroncovasculares y periféricas que comprometen todos los lóbulos pulmonares, con mayor compromiso de los lóbulos inferiores, donde además se identifica componente atelectásico. Sonda enteral con extremo distal infradiafragmático. Catéter venoso epicutáneo izquierdo con extremo distal insinuado en vena cava. Aumento de tamaño parotídeo izquierdo y masa ovalada cervical ipsilateral de 36 x 22 mm sugerente de conglomerado adenopático, asociados a aumento de atenuación de los tejidos blandos adyacentes. Edema generalizado del tejido subcutáneo de la pared torácica, mayor en región pectoral derecha. Fractura antigua del séptimo arco costal izquierdo. No se observa lesiones óseas destructivas.

Impresión diagnóstica:
Examen sin evidencias de tombroembolismo pulmonar. Signos tomográficos de sobrecarga ventricular derecha e hipertensión pulmonar. Neumonía multifocal concordante con antecedente clínico. Leve derrame pleural bilateral, mayor a derecha. Ateromatosis aortocoronaria. Calcificaciones en válvula aórtica. Proceso inflamatorio cervical y facial izquierdo, con aumento de tamaño de la parótida y masa cervical alta sugerente de conglomerado adenopático.